Tomografía computada de tórax

Descripción de hallazgos:
Traquea y bronquios permeables. Secreciones traqueales. Parénquima pulmonar sin focos de condensación ni nódulos sospechosos. Enfisema pulmonar leve. No se observa derrame pleural. Grandes vasos del mediastino de trayecto y calibre conservado. Placas de calcio en la pared aórtica que se distribuyen en el cayado y aorta descendente. Placa cálcica aislada en la raíz aórtica. Calcificaciones de arterias coronarias. Corazón con aumento de tamaño a expensas del VI. Linfonodos mediastínicos levemente aumentados de tamaño.

Impresión:
Aterosclerosis aórtica y coronaria. Cardiomegalia.